Descripción de hallazgos:
Arbol traqueobronquial principal permeable. Tubo traqueal bien posicionado. Extenso defecto de la pared traqueal póstero-lateral derecha, sin cambios respecto a examen previo. Persiste una colección de gas, que mide 8.5 x 3 cm y se distribuye por el vértice del campo pulmonar derecho, aparentemente comunicando también con la región proximal de estómago ascendido, posiblemente a nivel de la anastomosis. Han aparecido opacidades en vidrio esmerilado de distribución peribronquial izquierda y también focos de condensación. Enfisema de partes blandas de pared torácica derecha subescapular. Colección hidroaérea por delante del tronco venoso izquierdo y por detrás del manubrio esternal, que se extiende hacia caudal hasta la región prevascular, sin cambios No se observa aumento de la densidad tomográfica del tejido adiposo mediastínico. El estómago ascendido se observa con escasa cantidad de líquido. Derrame pleural bilateral de moderada cuantía, a derecha con realce de las hojas pleurales. Corazón de tamaño normal. No observo neumotórax. Hay una vía venosa por vía yugular interna derecha que tiene su extremo distal en vena cava superior.

Impresión:
Extensa solución de continuidad de la pared traqueal póstero-lateral derecha con formación de una colección de gas peritraqueal que también comunica con estómago ascendido a nivel de la anastomosis proximal. Colección hidroaérea del mediastino ántero-superior, con mayor componente de gas que en estudio previo. No se observa signos de mediastinitis difusa. Derrame pleural bilateral, a derecha con signos de estar complicado (realce pleural). Las opacidades del parénquima pueden corresponder a aspiración o enfermedad infecciosa pulmonar